Informe de TC de tórax

Hallazgos:
Signos de neumomediastino que se extiende hasta las carótidas comunes. Árbol tráqueo-bronquial principal permeable. Se observa tubo endotraqueal con extremo distal a aproximadamente 6,9 cm de la carina Grandes vasos mediastínicos de trayecto y calibre normal. Extenso neumotórax derecho con tubo de drenaje pleural que ingreso desde la base pulmonar hacia el vértice. Se observa desplazamiento de las estructuras mediastínicas hacia contralateral. Moderado derrame pleural izquierda con atelectasia pasiva del lóbulo inferior. No se observa linfonodos mediastínicos aumentados de tamaño. Corazón de tamaño normal. Esófago de calibre normal con signos de gastroyeyuno anastomosis y sonda naso enteral in situ

Impresión:
Extenso neumotórax derecho con tubo pleural in situ. Neumomediastino.